Tomografía computada de tórax
Hallazgos: Árbol traqueo-bronquial principal permeable. Discreto engrosamiento parietal bronquial difuso. Pulmones sin imágenes de condensación, no se observa nódulos de carácter sospechoso. Tenue patrón de atenuación en mosaico, de predominio en las bases, inespecífico. Superficies pleurales y pericardio sin alteraciones. Corazón de tamaño normal. Persiste aneurisma del septo interauricular, sin cambios. Grandes vasos mediastínicos de trayecto y calibre normales. Tronco de la arteria pulmonar de 26 mm de diámetro. No se observan linfonodos mediastínicos aumentados de tamaño. Espondilosis dorsal leve. No se observa lesiones óseas de carácter agresivo. Nódulo tiroideo hipovascular izquierdo.
Impresión: Nódulo tiroideo izquierdo.